TC de tórax

Hallazgos:
Ocupación del lumen en forma parcial por secreciones del bronqujo para el segmento basal lateral del lóbulo inferior derecho. El resto de la vía aérea principal se encuentra permeable y de calibre conservado. Pulmones adecuadamente insuflados. Atelectasia y condensación en el lóbulo inferior izquierdo, asociada a leve cantidad de derrame pleural. No se identifican nódulos pulmonares sospechosos. Algunas atelectasias subsegmentarias en el lóbulo superior izquierdo. Corazón de tamaño normal. Pericardio sin alteraciones. Grandes vasos mediastínicos de calibre y trayecto conservado. El tronco de la arteria pulmonar mide 26 mm, la aorta ascendente mide 28 mm y la aorta descendente mide 23 mm, de diámetro mayor respectivamente. No se observan linfonodos mediastínicos aumentados de tamaño. Sonda enteral cruzando por el esófago, con su extremo distal infradiafragmático. Esqueleto óseo torácico sin lesiones destructivas.

Impresión diagnóstica:
Atelectasia y derrame pleural basal izquierdo leve.